Descripción de hallazgos: Examen técnicamente adecuado, con buena opacificación de la arteria pulmonar y sus ramas. Pequeño defecto de llene en rama subsegmentaria basal lateral del LID, sugerente de trombo de aspecto agudo. Tronco de la arteria pulmonar de 35 mm de diámetro. Cámaras cardiacas aumentadas de tamaño, con relación VD/VI < 1. Leve derrame pericárdico, con bolsillo anterior de hasta 15 mm. Aorta ascendente de 44 mm de diámetro. Ateromatosis calcificada de vasos supraaórticos y aorta. Marcapasos en hemitórax izquierdo con extremos de electrodos en aurícula y VD. No se observan linfonodos mediastínicos aumentados de tamaño. Leve derrame pleural derecho. Árbol traqueo-bronquial principal permeable. Engrosamiento de las paredes bronquiales en la base pulmonar derecha. Ocupación completa por contenido mucoso del bronquio para el lóbulo inferior izquierdo, asociado a foco de condensación - Atelectasia en el lóbulo inferior izquierdo. Opacidades nodulares centrolobulillares en el segmento apicoposterior del lóbulo superior izquierdo. Enfisema centroacinar moderado en ambos lóbulos superiores.. Fracturas en los arcos laterales de la séptima a la décima costillas derechas, sin signos de consolidación. Pequeña hernia hiatal no complicada.
Impresión: Defecto de llene subsegmentario derecho, sugerente de tromboembolismo pulmonar agudo, sin signos de sobrecarga ventricular derecha. Dilatación del tronco de la arteria pulmonar y de aorta ascendente. Foco de condensación - Atelectasia del LII, con obstrucción mucosa de su bronquio. Opacidades nodulares centrolobulillares en vidrio esmerilado en LSI, de probable etiología inflamatoria - Infecciosa, patrón atípico para COVID 19. Cardiomegalia. Leve derrame pericárdico y leve derrame pleural derecho. Ateromatosis cálcica aórtica y supraaórtica. Fracturas costales derechas. Hernia hiatal, no complicada.